Informe de TC de tórax

Hallazgos:
Vía aérea central permeable. Engrosamiento septal liso bilateral y del intersticio axial asociado a áreas parcheadas bilaterales con atenuación en vidrio esmerilado y de relleno alveolar perihiliares en lóbulos inferiores. No se observa nódulos de morfología sospechosa. Derrame pleural laminar bilateral. Adenopatías cervicales inferiores izquierdas, hiliares y mediastínicas, confluentes, de hasta 15 mm. Corazón aumentado de tamaño, con marcada dilatación de las aurículas y morfología tubular de los ventrículos. Aumento de grosor de la pared del VD hasta 7 mm. Extensa calcificación parietal del atrio izquierdo y fina calcificación del atrio derecho. Válvula protésica mitral, no se observa colecciones periprotésicas. Ateromatosis calcificada de vasos coronarios. No se identifica derrame, engrosamiento ni calcificaciones en el pericardio. Marcapasos en región pectoral izquierda, con electrodo continuo, con extremo distal en VD. Electrodos epicárdicos. Aorta torácica de calibre conservado, con calcificaciones parietales. Válvula aórtica tricuspíde. Acentuada dilatación del tronco de la arteria pulmonar, mide 59 mm de diámetro, asociado a dilatación de las ramas arteriales pulmonares segmentarias y calcificaciones parietales y de sus ramas principales. No se observa defectos de llenado sugerentes de trombos de tipo agudo ni crónico. Dilatación de las venas cavas superior e inferior, del seno coronario y de sus tributarias. Catéter yugular derecho, con extremo distal en atrio derecho. Arterias bronquiales de calibre normal. Esqueleto sin lesiones infiltrativas. Alambres de esternotomía continuos. Nódulos tiroideos bilaterales hasta 8 mm. Pequeña hernia hiatal. Hígado cirrótico, con dilatación de las venas suprahepáticas. Dos lesiones focales hipervasculares de 9 mm. Colección subcapsular hepática en el segmento V de aproximadamente 46 mm. Signos de edema del tejido adiposo del mesenterio. Signos de nefropatía crónica bilateral. Quistes renales derechos de aspecto simple de hasta 19 mm. Adenopatía retroperitoneal de 15 mm. Hernia de la línea media supraumbilical con contenido adiposo por defecto de 25 mm, sin signos de complicación.

Impresión:
Signos de patología cardiaca restrictiva y de hipertensión pulmonar, según lo descrito. Signos de edema pulmonar. Adenopatías cervicales inferiores izquierdas, hiliares y mediastínicas. Línea ateromatosis aortocoronaria. Derrame pleural laminar bilateral. Nódulos tiroideos.